TC DE TÓRAX
HALLAZGOS: Se obtiene adecuada opacificación de la aorta torácica, ramas supraórticas y principales ramas de la aorta abdominal superior, las cuales se observan permeables, de trayecto y calibre normales. Tronco de arteria pulmonar, ramas principales y segmentarias, de calibre normal, permeables, sin defectos de llene endoluminales sugerentes de trombos. Defecto de llene endoluminal en vena subclavia derecha, compatible con trombo el cual se extiende aproximadamente 3.5 cm distal al troncovenoso braquicefálico. Corazón de tamaño normal. Tráquea y bronquios fuentes de calibre normal, permeables. No se observan linfonodos mediastínicos e hiliares mayores de 10 mm. Volúmes pulmonares normales, sin alteraciones parenquimatosas. No hay signos de derrame pleural ni neumotórax.
IMPRESIÓN: Resto del estudio sin hallazgos patológicos.